HALLAZGOS: Árbol traqueo-bronquial principal permeable. Atelectasias subsegmentarias bibasales. Mínimo enfisema centrolobulillar. No se observan imágenes de condensación ni nódulos sospechosos. Superficies pleurales y pericardio sin alteraciones. Corazón de tamaño normal. Grandes vasos mediastínicos de trayecto y calibre normales. El tronco de la arteria pulmonar mide 20 mm. Leve ateromatosis cálcica aórtica. Adenopatías hiliares bilaterales de hasta 25 mm a derecha y 10 mm a izquierda, y mediastínicas subcarinales, prevasculares y en ventana aorto-pulmonar de hasta 12 mm. Nódulos tiroideos bilaterales de hasta 8 mm. Esqueleto torácico sin lesiones traumáticas ni sustitutivas.
IMPRESIÓN DIAGNÓSTICA: Adenopatías hiliares y mediastínicas de aspecto inespecífico. Mínimo enfisema. Atelectasias subsegmentarias bibasales. Ateromatosis aórtica. Nódulos tiroideos bilaterales.